Hallazgos: Árbol traqueo-bronquial principal permeable. Bronquiectasia cilíndrica aislada en el segmento apical del lóbulo superior derecho. No se observa imágenes de condensación. Dos nódulos pulmonares sólidos, uno de 3 mm ubicado en el segmento superior del lóbulo inferior derecho (Imagen 166), y otro pequeño nódulo subpleural de 2 mm ubicado en el segmento basal posterior del lóbulo inferior izquierdo. (Imagen 205). Nódulo de 4 mm en el lóbulo inferior izquierdo (imagen 245). Superficies pleurales y pericardio sin alteraciones. Corazón de tamaño normal. Grandes vasos mediastínicos de trayecto y calibre normales. Ganglio paracardíaco aumentado de tamaño, mide 8 mm No se observa linfonodos mediastínicos ni axilares aumentados de tamaño. Esqueleto torácico sin lesiones óseas traumáticas ni infiltrativas evidentes. Imagen ovalada hipodensa en el lóbulo tiroideo izquierdo.
Impresión diagnóstica: Pequeños nódulos pulmonares inespecíficos. Adenopatía paracardíaca. Bronquiectasia cilíndrica derecha.